Tomografía computada de tórax

Hallazgos:
Tráquea y bronquios principales permeables, de calibre conservado. Corazón de tamaño normal. No se observa derrame pericárdico. Aorta y ramas supraaórticas principales permeables, de calibre normal. No se identifican adenopatías mediastínicas. En el parénquima pulmonar no se observan condensaciones, nódulos ni masas. No se observa derrame pleural ni neumotórax.

Impresión:
Examen sin hallazgos de significado patológico.